INFORME DE TC DE TÓRAX

HALLAZGOS:
Tráquea y bronquios principales permeables y de calibre normal. En el segmento medial del lóbulo inferior derecho se observa un pequeño nódulo de 3 mm de diámetro. No se observan otros nódulos. No observo focos de condensación ni signos de compromiso intersticial. Superficies pleurales normales. Grandes vasos de configuración y calibre conservado. Corazón de tamaño normal. No se observa linfonodos hiliares o mediastínicos aumentados de tamaño.

IMPRESIÓN:
Pequeño nódulo pulmonar derecho de aspecto tomográfico indeterminado. No se observan otros hallazgos.